Hallazgos: Examen técnicamente adecuado con buena opacificación de la arteria pulmonar y sus ramas. No se aprecian defectos de llene en las ramas de la arteria pulmonar compatibles con trombos. Tronco de la arteria pulmonar de 24 mm de diámetros. Cámaras cardíacas de tamaño conservado con relación VD/VI menor a 1. Pericardio sin alteraciones. Grandes vasos mediastínicos de trayecto y calibre conservado. No se observan linfonodos mediastínicos aumentado de tamaño. Superficie pleural sin alteraciones. No se observa derrame pleural. Tráquea y bronquios principales permeables. No se identifica imagen de condensación ni nódulos pulmonares. Atelectasia subsegmentaria basal izquierda. Esqueleto torácico sin lesiones traumáticas ni destructivas. Signos de gastrectomía parcial.
Impresión: Examen sin evidencia de tromboembolismo pulmonar.